Antecedentes clínicos:
Marcapasos reciente. Control neumotórax. Obs enfermedad pulmonar difusa.

Hallazgos:
Tráquea y bronquios permeables. El neumotórax izquierdo es leve en este control. Signos enfermedad pulmonar intersticial caracterizado por retículo, bronquiectasias por tracción y panal bilateral, de predominio inferior. Opacidad atelectásica en el lóbulo inferior izquierdo. No se observan focos de condensación ni nódulos mayores de 5 mm. Aorta torácica y arteria pulmonar principal de calibre conservado. La arteria es pulmonar a derecha e izquierda de mayor calibre que lo habitual, mide 32 mm. Dilatación de arterias segmentarias. Corazón con aumento de tamaño del VD. Electrodos marcapasos proyectado en aurícula derecha y VD. Linfonodos mediastínicos levemente aumentados de tamaño. Estructura ósea sin lesiones. Quiste renal izquierdo.

Impresión diagnóstica:
Leve neumotórax izquierdo. Enfermedad pulmonar intersticial compatible con neumonía intersticial usual. Signos sospechosos de hipertensión pulmonar.